Tomografía computada de tórax

ANTECEDENTES CLINICOS: Ca de esófago operado. Control colecciones pleurales y mediastínicas. Ascenso gástrico retroesternal, de características normales. No se observan colecciones mediastínicas. Al comparar con estudio previo han disminuido el derrame pleural bilateralmente y el escaso neumotórax que estaba presente en el estudio previo. A derecha se instaló un tubo de drenaje pleural, bien situado en la base y en relación a una de las colecciones visibles. Foco de condensación de aspecto atelectásico en los lóbulos inferiores y lóbulo medio. No han aparecido otras opacidades pulmonares patológicas. Corazón y grandes vasos sin variaciones.